Informe de TC de tórax

Hallazgos:
Árbol tráqueo bronquial permeable. Persisten opacidades lineales de aspecto residual en el segmento posterior del lóbulo superior derecho y basal lateral del inferior izquierdo. Nódulo basal lateral del lóbulo inferior izquierdo de mayor tamaño que en estudio previo, mide 22 mm y medía 17 mm en el mismo eje. El nódulo del segmento basal lateral del lóbulo inferior derecho, presenta algunas imágenes aéreas en su interior, sugerente de cavitación, de similar tamaño que en estudio previo (15 mm). No se observan otros nódulos ni condensación. Cambios quirúrgicos y suturas en ambos hemitórax. No se observa derrame pleural. Grandes vasos de trayecto y calibre conservados. Corazón de tamaño normal. Pericardio sin alteraciones. Reservorio de quimioterapia subcutáneo supraclavicular derecho, con extremo distal que impresiona insinuado en aurícula derecha. No se observan lesiones óseas traumáticas ni destructivas.

Impresión:
Aumento de tamaño del nódulo pulmonar basal izquierdo. Nódulo pulmonar basal derecho con signos de cavitación. Resto del estudio sin variaciones.